TOMOGRAFÍA COMPUTADA DE TÓRAX
DESCRIPCIÓN DE HALLAZGOS: Artefacto por movimiento respiratorio. Árbol tráqueo bronquial principal permeable. Opacidades en vidrio esmerilado en los lóbulos superiores, algunas confluentes, mal definidas, peribroncovasculares, asociadas a algunas densidades lineales periféricas y disminución de volumen de dichos lóbulos. No se observan nódulos sospechosos. Moderado derrame pleural bilateral, a derecha ha aumentado y a izquierda ha disminuido de cuantía. Catéter con extremo distal en la región posterolateral del espacio pleural izquierdo. Corazón de tamaño normal. Pericardio sin alteraciones. Tronco arterial pulmonar de calibre normal. La aorta ascendente, mide 33 mm. Trombosis de aspecto agudo de la vena yugular derecha. Pequeña adenopatía paracardíaca derecha de 7 mm. No se observa otros linfonodos mediastínicos mayores a 10 mm. Esqueleto torácico sin lesiones óseas traumáticas ni destructivas. Sonda enteral con su extremo distal en abdomen.
IMPRESIÓN: Opacidades en vidrio esmerilado en lóbulos superiores, que puede estar en contexto de edema pulmonar o de daño alveolar en contexto de cuadro sistémico. Moderado derrame pleural bilateral, mayor a derecha. Trombosis de aspecto agudo de la vena yugular derecha.